Descripción de hallazgos: Examen técnicamente adecuado, con buena opacificación de la arteria pulmonar y sus ramas. Defectos de llene para la rama medial del lóbulo medio y otro pequeño para segmentos basales posteriores del lóbulo inferior derecho, compatibles con trombos. Dudoso defecto de llene en la aurícula derecha, podría corresponder a trombo. Tronco de la arteria pulmonar de 26 mm de diámetro. Cámaras cardiacas de tamaño conservado, con relación VD/VI < 1. Pericardio sin alteraciones. Grandes vasos mediastínicos de calibre y trayecto habituales. Adenopatías paraaórticas y subcarinales de hasta 12 mm de diámetro menor. Leve derrame pleural izquierdo. Atelectasia pasiva basal izquierda. Árbol traqueo-bronquial principal permeable. Pulmones adecuadamente insuflados, sin imágenes de condensación ni nódulos sospechosos. Esqueleto torácico sin lesiones evidentes. Suturas metálicas en estómago. Masas retroperitoneales compatibes con adenopatías.
Impresión: Tromboembolismo pulmonar agudo para ramas mediales del lóbulo medio y subsegmentarias en el LID derecho, sin signos de sobrecarga ventricular. Dudoso defecto de llene la aurícula derecha, podría corresponder a un trombo a este nivel. Adenopatías mediastínicas y retroperitoneales. Leve derrame pleural izquierdo.